Informe de TC de tórax
Hallazgos: Tráquea y bronquios principales de calibre normal, permeables. Moderado enfisema centrolobulillar, confluente bilateral, de predominio lóbulos superiores. Múltiples nódulos pulmonares de predominio en ambas de bases hasta 5 mm, algunos adyacentes a estructuras vasculares. Existe un nódulo de mayor tamaño de 8 mm adyacente a una banda atelectásica subsegmentaria en lóbulo inferior izquierdo (imagen 220). Opacidad nodular irregular y algo alargada de 10 mm en lóbulo medio (imagen 206). Bandas atelectásicas subsegmentarias bibasales. No se observa derrame pleural ni pericárdico. Corazón de tamaño normal. Extensas calcificaciones en vasos coronarios. Arteria pulmonar de calibre conservado. Aorta de calibre normal, con ateromatosis mixta del cayado, al igual que en troncos vasculares supraaórticos. Linfonodos mediastínicos menores de 10mm. Linfonodos retrocrurales de hasta 4mm. No se identifican lesiones óseas destructivas. Hemangioma en cuerpo vertebral de T10. Secuela de fractura antigua en 9ª y 10º arco costal derechos. Nódulos tiroideos bilaterales, el mayor a derecha de 10 mm.
Impresión diagnóstica: Múltiples nódulos pulmonares, de naturaleza indeterminada. Opacidad nodular irregular en lóbulo medio y otro nódulo basal izquierdo adosado a banda parenquimatosa, que se sugiere control estricto. Moderado enfisema pulmonar . Ateromatosis aortocoronaria y de tronco vasculares supraaórticos.